Hallazgos. Tráquea y bronquios de calibre normal, permeables. Nódulo de 7 mm en segmento basal medial del lóbulo inferior derecho (imagen 241). No se identifica áreas de condensación. Pequeñas placas pleurales calcificadas en el lóbulo inferior derecho. No se evidencia derrame pleural. Corazón de tamaño normal. Arteria pulmonar de calibre conservado. Aorta calibre y trayecto normales. No se identifica adenopatías en mediastino. No se observa lesiones óseas.

Impresión:
Nódulo pulmonar de naturaleza indeterminada en el lóbulo inferior derecho. Pequeñas placas pleurales calcificadas derechas, inespecíficas.